Tomografía computada de tórax

Hallazgos:
Densidades reticulares periféricas en ambos pulmones, en algunas asociadas a bronquioloectasias por tracción. También se observa algunas áreas de atenuación parchadas en vidrio esmerilado. Hacia los lóbulos superiores estas densidades reticulares se mezclan con áreas de compromiso enfisematoso paraseptal y centro lobulillar. No se observa panal como alteración principal. En el mediastino anterior se observa una masa con densidad de partes blandas de 6.6 cm de diámetro en el eje mayor. Adyacente a ella en la región aorto pulmonar se observa otra imagen de similares características de aproximadamente 4.7 cm de diámetro en el eje mayor, sin una clara interfase de separación con la rama izquierda de la arteria pulmonar. Abundantes placas calcificadas de las paredes aórticas. En el mediastino mayor se observa algunos linfonodos paratraqueales y precarinales calcificados. También se observa algunos linfonodos subcarinales e hiliares derechos calcificados. Cámaras cardiacas de tamaño normal. Calcificaciones en el plano de la válvula aórtica y anillo de la válvula mitral. Calcificaciones en arterias coronarias. Incidentalmente en los cortes abdominales se observa cambios morfológicos en el hígado, sugerentes de daño crónico, asociado a abundante circulación colateral y aumento de tamaño del bazo.

Impresión:
Enfermedad pulmonar difusa con elementos de fibrosos y distribución cortical. El diagnóstico diferencial incluye UIP, NSIP y alveolitis extrínseca. Enfisema pulmonar. Masas en mediastino anterior y ventana aorto pulmonar, posiblemente adenopatías. Ateromatosis cálcica aórtica y coronaria. Signos de daño hepático crónico e hipertensión portal.